Hallazgos:
Tráquea y bronquios principales permeables. En el parénquima pulmonar no se observan focos de condensación. Nódulo calcificado de aspecto benigno de 3 mm, localizado en el segmento apical anterior derecho (Imagen 133). Otros pequeños nódulos menores a 3 mm de forma poligonal, que pueden corresponder a linfonodos intraparenquimatosos, en el LSI y LID (Imágenes 128 y 202). Atelectasias subsegmentarias bilaterales, adyacentes a los cuerpos vertebrales. No se identifica derrame pleural ni pericárdico. Bazo de tamaño normal. Grandes vasos mediastínicos de calibre conservado. Ateromatosis aórtica parcialmente calcificada. No se observan linfonodos mediastínicos aumentados de tamaño. No se observan lesiones óseas traumáticas ni destructivas.

Impresión:
Ateromatosis aórtica.